Tomografía computada de tórax

Descripción de hallazgos:
Aorta de calibre normal, permeable, con placas de ateroma calcificadas especialmente a nivel del arco. No se observan imágenes sugerentes de disección, hematomas intramurales o ulceras penetrantes. Arteria pulmonar permeable, de calibre normal, sin defectos de llenado sugerentes de tromboembolismo pulmonar. Leve aumento de tamaño cardiaco. Calcificaciones en relación a válvula aortica. Linfonodos mediastínicos calcificados. Traquea y bronquios principales permeables. Pulmones bien insuflados. En el lóbulo superior derecho se observan algunas bandas atelectásicas retractiles asociadas a bronquiectasias por tracción. No se observan focos de condensación ni masas pulmonares. No se observa derrame pleural ni pericardico. Hígado, via biliar, rinones, bazo, páncreas y glandulas suprarrenales, sin alteraciones. No se observa vesicula biliar ni utero. No hay masas anexiales. No hay asas dilatadas en rango patológico. No se observa ascitis ni linfoadenopatías.

Impresión:
Examen sin evidencias de sindrome aortico agudo.